TC de tórax
Descripción de hallazgos: En este examen se logra una adecuada opacificación de la arteria de pulmonar y sus ramas. Defecto de llene central asociado a dilatación luminal, en la arteria para el lóbulo medio e inferior derecho. Resto de los grandes vasos hiliares y mediastínicos de calibre y trayecto normal. Corazón y ambos ventrículos, son de tamaño normal, con relación VD/VI < 1 en este estudio no gatillado. Árbol traqueo-bronquial principal permeable. Tubo traqueal con extremo distal a 40 mm de la carina. Extenso foco de condensación que compromete el lóbulo inferior izquierdo. Algunos focos de condensación de predomino periférico, en el segmento basal posterior derecho y centrales en la língula inferior. Leve derrame pleural derecho. No se observa derrame pericárdico. No se identifican adenopatías mediastínicas. Placas calcificadas aórticas y en arterias coronarias. Paso de sonda a través del esófago y fondo gástrico. Esqueleto torácico sin lesiones traumáticas o destructivas.
Impresión: Hallazgos compatibles con tromboembolismo pulmonar, sin signos de sobrecarga del ventrículo derecho. Focos de condensación bilaterales, el mayor en el lóbulo inferior izquierdo. Leve derrame pleural izquierdo Placas calcificadas aórticas y en arterias coronarias.